Descripción de hallazgos: Árbol tráqueo-bronquial principal permeable. Grandes vasos mediastínicos de trayecto y calibre normal. Pequeños nodulos pulmonares calcificados en el lobulo inferior derecho. Linfonodos hiliares derechos calcificados. No se observa derrame pleural. No se observa linfonodos mediastínicos aumentados de tamaño. Corazón de tamaño normal. Extensas calcificaciones en territorio coronario
Impresión: Nodulos pulmonares calcificados y ganglios hiliares ipsilaterales calcificados, compatible con secuelas de primoinfección TBC. Ateromatosis calcica coronaria.